Tomografía computada de tórax

Descripción de hallazgos:
Examen técnicamente adecuado, con buena opacificación de la arteria pulmonar y sus ramas. No se observan defectos de llene en el árbol arterial pulmonar compatibles con trombos. Tronco de la arteria pulmonar de 24 mm de diámetro. Cámaras cardiacas de tamaño conservado, con relación VD/VI menor a 1. Superficie pericárdica sin alteraciones. Placa de ateroma calcificadas en arterias coronarias. Grandes vasos mediastínicos de calibre conservados. Placas ateroma calcificadas en aorta y vasos supraaórticos. Adenopatías paratraqueales inferiores derechas de hasta 12 mm, subcarinal, subaórticase, paraórticas e hiliares bilaterales. No se observa derrame pleural. Árbol traqueo-bronquial principal permeable. Extensa panalización, bronquiectasias y bronquiolectasias por tracción, periféricas, con gradiente ápico basal. Se asocia a áreas de opacidad en vidrio esmerilado en las mismas áreas afectadas, predominantemente periféricas, afectando todos los lóbulos pulmonares. Esqueleto torácico no se observan lesiones óseas destructivas. Cambios degenerativos dorsales.

Impresión:
Examen sin evidencias de tromboembolismo pulmonar. Enfermedad pulmonar fibrosante difusa, con patrón compatible con UIP. Opacidades en vidrio esmerilado periféricas bilaterales, hallazgos sugerentes de neumonía por COVID 19. Adenopatías mediastínicas e hiliares. Ateromatosis aórtica, vasos supraaórticos y en arterias coronarias.